Descripción de hallazgos:
Árbol traqueo-bronquial principal permeable. Atelectasias subsegmentarias de lóbulo medio y basal posterior derecha. Se identifican en el pulmón derecho, condensaciones parcheadas con halo en vidrio esmerilado periférico, de distribución periférica y peribroncovascular, principalmente en lóbulo superior y en el segmento superior del lóbulo inferior. pulmonares. Además existe engrosamiento del intersticio axial derecho de forma difusa y septal del segmento basal medial ipsilateral. Superficies pleurales y pericardio sin alteraciones. Corazón de tamaño normal. Grandes vasos mediastínicos de trayecto y calibre normales. No se observan linfonodos mediastínicos aumentados de tamaño. Esqueleto torácico sin lesiones.

Impresión:
Condensaciones pulmonares parcheadas multifocales derechas de distribución periférica y peribroncovascular, asociados a engrosamiento del intersticio axial y engrosamiento septal del segmento basal medial ipsilateral, hallazgos que pueden estar en el contexto de cuadro inflamatorio-infeccioso. Se sugiere controlar imagenológicamente posterior a tratamiento.